Hallazgos: Traquea permeable. Aumento de tamaño de linfonodos mediastínicos paratraqueales superiores bilaterales, para aórticos paratraqueal inferior bilateral mayor a derecha en donde se observan áreas necróticas, subcarinal. Estas adenopatías son confluentes y conforman una masa que determina estenosis del bronquio fuente derecho y oclusión del bronquio del LSD. Grandes vasos mediastínicos de trayecto y calibre normal. Pulmones bien insuflados, sin imágenes de condensación. Nódulo de 6 mm en el segmento apical del LSD. No se observa derrame pleural. Corazón de tamaño normal.
Impresión: Nódulo pulmonar del LSD de naturaleza indeterminada. Masa de adenopatías mediastínica. Considerar dentro de los diagnósticos síndrome linfoproliferativo.